Tomografía computada de tórax
Descripción de hallazgos: Catéter de hemodiálisis ingresando por arteria subclavia derecha, con su extremo distal en arco aórtico. Línea venosa izquierda ingresando por subclavia con su extremo distal en vena cava superior. No se observa neumotórax. No se observa hematoma mediastínico. Sonda enteral avanzada hasta estómago. Derrame pleural laminar bilateral. Focos de condensación en ambos lóbulos inferiores. Tubo endotraqueal en posición adecuada.